Tomografía computada de tórax
Hallazgos: Árbol traqueo-bronquial principal permeable. Sin imágenes de condensación. Algunas opacidades en vidrio esmerilado mal definidas parahiliares y en segmentos basales izquierdos. Escasos cambios fibróticos periosteofíticos en segmento superior y basal medial del LID. No se observa nódulos pulmonares. Superficies pleurales y pericárdica sin alteraciones. Leve derrame pericárdico. Corazón de tamaño normal. Grandes vasos mediastínicos de trayecto y calibre normales. No se observan linfonodos mediastínicos aumentados de tamaño. Esqueleto torácico sin lesiones infiltrativas evidentes. Cambios degenerativos de la columna dorsal. Imagen quística en la cabeza humeral derecha de aspecto no agresivo. Planos musculares y adiposos de aspecto tomográfico conservado. No se observan colecciones de procesos expansivos. Esteatosis hepática.
Impresión: Leve derrame pericárdico. Escasas opacidades en vidrio esmerilado basales izquierdas, posiblemente inflamatorias. Aterosclerosis aórtica.